Tomografía computada de tórax

Hallazgos:
Sepsis foco pulmonar versus abdominal, isquemia arterial mesentérica, fístula enterocutánea, neoplasia pulmonar, EPOC. Se cuenta con tomografía del 24 agosto de 1019. Hallazgos. Vía aérea principal permeable. Ha aparecido leve derrame pleural bilateral. No se observa focos de condensación. La lesión cavitada del lóbulo inferior derecho no ha variado significativamente de tamaño pero su pared presenta mayor grosor que en examen previo, mide 7 mm máximo versus 5 mm en examen previo. Grandes vasos mediastínicos permeables. Imagen hipodensa rodeando el catéter yugular derecho a nivel de la vena yugular interna derecha y de la vena braquiocefálica ipsilateral, con aspecto de trombo adosado catéter. Persiste dilatación y defectos de llenado hipodensos en rama de la arteria pulmonar para el segmento basal posterior del lóbulo inferior derecho compatible con trombo y en los segmentos basales del lóbulo inferior izquierdo. Corazón sin cambios, no se observa derrame pericárdico. Sonda enteral avanzada a abdomen. Adenopatías mediastínicas paratraqueales superiores e inferiores derechas y subcarinales, estas últimas en conglomerado con centro hipodenso, de hasta 26 mm. Pequeñas adenopatías hiliares bilaterales, también con áreas hipodensas. Resto sin variaciones significativas.

Impresión:
Derrame pleural bilateral leve. Pequeño trombo adosado a catéter yugular derecho.